Descripción de hallazgos: Tráquea y bronquios principales permeables. Ascenso de la cúpula frénica izquierda. Similar tamaño y densidad de los nódulos en vidrio esmerilado del segmento superior del lóbulo inferior izquierdo, miden 5 y 4 mm (imágenes 149 y 163). Nódulos de 3 mm en el segmento apicoposterior del lóbulo superior izquierdo, sin variaciones. Pequeños nódulos pulmonares calcificados izquierdos, benignos. Opacidades en vidrio esmerilado de distribución subpleural de los lóbulos inferiores, sin panal ni bronquiectasias por tracción, que no se resuelven en prono y que impresionan de mayor cuantía. No se han agregado focos de condensación ni otros nódulos pulmonares. Superficies pleurales sin alteraciones. Corazón de tamaño normal. Pericardio fino. Calcificaciones de la arteria coronaria izquierda. Grandes vasos mediastínicos de trayecto y calibre normal. Calcificaciones parietales de la aorta. No se observa linfonodos aumentados de tamaño. Esqueleto torácico sin lesiones traumáticas ni destructivas. Nódulo mamario izquierdo de 11 mm en la unión de los cuadrantes internos.
Impresión: Nódulos en vidrio esmerilado en seguimiento del lóbulo inferior izquierdo, sin cambios respecto a estudio previo. Enfermedad pulmonar intersticial con patrón indeterminado para neumonía intersticial usual. Ateromatosis aortocoronaria. Nódulo mamario izquierdo.